Hallazgos: Extenso enfisema de las partes blandas de mayor cuantía de la región cervical que se extiende discretamente hacia el mediastino prevascular y visceral por sobre el nivel de la carina. Árbol traqueo-bronquial principal permeable, sin observar solución de continuidad. No se observa foco de condensación ni nódulos sospechosos. Quiste aéreo de 10 mm en el segmento posterior del lóbulo superior derecho, sin cambios. Bronquiolectasias en segmentos basales del lóbulo inferior derecho asociado a una cavidad de contenido aéreo periférica en su espesor de 61 x 12 mm, sin cambios respecto a estudio previo. Ha aparecido leve derrame pleural izquierdo. Leve derrame pleural derecho de similar cuantía. No se observa neumotórax ni tampoco colecciones mediastínicas. Se han instalado tornillos transpediculares y barras de fijación en columna dorsal y apareció neumorraquis. Luxación antero inferior glenohumeral derecha, asociado a sobredistensión sinovial por líquido 57 x 37 mm. Catéter venoso central de inserción periférica izquierda con extremo distal insinuado en vena cava superior. Resto sin cambios.
Impresión: Extenso enfisema de partes blandas cervical y toracoabdominal. Mínimo neumomediastino y neumorraquis. Leve derrame pleural bilateral.